Hallazgos:
Examen limitado por marcado artefacto de movimiento respiratorio, que disminuye la calidad de imagen. Vía aérea principal permeable. Focos de condensación que comprometen los segmentos superiores de los lóbulos inferiores. Atelectasia de los segmentos basales de dichos lóbulos. Opacidades nodulares de relleno alveolar peribroncovasculares en el segmento posterior del lóbulo superior derecho, la mayor de 12 mm y en la língula de 21 mm. Derrame pleural laminar izquierdo. Cisura de la vena ácigos, como variante anatómica. Grandes vasos mediastínicos permeables. Corazón de tamaño normal, no se observa derrame pericárdico. Catéter yugular izquierdo con extremo distal en vena cava superior. No se observaron adenopatías. Sin lesiones óseas de carácter agresivo.

Impresión:
Focos de condensación y atelectasia de lóbulos inferiores. Nódulos en el lóbulo superior derecho y en la língula, posiblemente en contexto inflamatorio.